Informe de TC de tórax

Hallazgos:
Vía aérea principal permeable. Tubo traqueal con extremo distal a 35 mm de la carina. Atelectasia de los segmentos basales posteriores y laterales de los lóbulos inferiores. Pequeños focos de condensación en los segmentos posteriores de los lóbulos superiores y superiores de los lóbulos inferiores. Leve engrosamiento septal liso pulmonar bilateral de predominio apical, posiblemente por edema intersticial. Grandes vasos mediastínicos de calibre normal. Catéter yugular derecho con extremo distal en vena cava superior. Corazón de tamaño normal, no se observa derrame pericárdico. Leve derrame pleural bilateral. No se observaron adenopatías. Aumento difuso de tamaño de la glándula tiroides. Sonda enteral avanzada a abdomen. Sin lesiones óseas de aspecto agresivo. Cambios quirúrgicos de gastrectomía parcial. Leve edema periportal. Lesión focal hepática periférica de 20 mm en el segmento V y pequeña lesión hipodensa cortical renal izquierda, inespecíficas.

Impresión:
Focos de condensación y atelectasia bilaterales. Leve derrame pleural bilateral. Bocio leve.